Tomografía computada de tórax
Hallazgos: Tráquea y bronquios principales permeables. No se observan focos de condensación ni nódulos sospechosos. Leve engrosamiento pleuroparenquimatoso apical bilateral, a derecha con discretas bronquielectasias periféricas. Tenue vidrio esmerilado subpleural posterior bibasal que impresiona hipoventilario. Superficies pleurales sin alteraciones. Corazón de tamaño normal. Calcificaciones coronarias. Pericardio fino. Grandes vasos mediastínicos permeables y de calibre normal. No se observan adenopatías mediastínicas. Linfonodo epipericárdico derecho y axilares bilaterales prominentes. Esqueleto tóracico sin lesiones de aspecto agresivo.
Impresión diagnóstica: Sin evidencia de diseminación torácica. Ateromatosis coronaria.